TC de tórax
Hallazgos: Árbol traqueo bronquial principal permeable. Nódulo de 17 mm del LID, con densidad grasa, sin cambios respecto a examen previo. Nódulo pequeño de 3 mm en segmento anterior del lóbulo superior derecho, sin cambios. Enfisema centrolobulillar y paraseptal de predominio en lóbulos superiores y basal derecho, sin evidencias de cambios significativos. Corazón de tamaño normal. Pericardio normal. Dilatación aneurismática de la aorta descendente de mayor diámetro de 37 mm, sin cambios respecto al examen previo. El tronco de la arteria pulmonar mide 26 mm con pequeña dilatación proximal. Ateromatosis con calcificaciones de aorta y arterias coronarias. Engrosamientos pleurales el mayor en relación a la tercera costilla izquierda, sin cambios en su magnitud. No se observan linfonodos mediastínicos aumentados de tamaño. Espondilosis de columna dorsal. No se evidencian lesiones traumáticas o destructivas.
Impresión: Enfisema pulmonar. Nódulo pulmonar derecho compatible con hamartoma. Pequeño nódulo pulmonar derecho de naturaleza indeterminada. Dilatación aneurismática de la aorta descendente. Placas pleurales bilaterales, sin cambios significativos. Ateromatosis aórtica y de arterias coronarias.